Informe de TC de tórax
Hallazgos: Examen técnicamente adecuado, con correcta opacificación de la arteria pulmonar y sus ramas. No se identifican defectos de llenado en el árbol arterial pulmonar principal. El tronco arterial pulmonar mide 33 mm, sin cambios. Corazón aumentado de tamaño, a expensas de las cámaras izquierdas. No se observa derrame pericárdico. Masa sólida en el lóbulo superior izquierdo (imagen 82) que ha aumentado de tamaño respecto a estudio anterior, mide actualmente entre 40 x 30 mm, rodeada por múltiples nódulos satélites de hasta 9 mm. Se asocia a adenopatía hiliar ipsilateral de 35 x 27 mm, la cual comprime las estructuras vasculares adyacentes sin ocluidas, amputando el bronquio del segmento apicoposterior del lóbulo superior izquierdo. Aparecido un nódulo pulmonar sólido subpleural de 8 mm (imagen 51). El resto del árbol traqueo-bronquial principal se encuentra permeable. Enfermedad pulmonar difusa fibrosante, caracterizada por opacidades reticulares bilaterales de predominio basal y subpleural, asociadas a bronquiectasias y bronquiolectasias por tracción y algunas opacidades en vidrio esmerilado, sin panalización, que no ha variado significativamente. No se observa derrame pleural. Mínimo neumotórax laminar derecho. Grandes vasos mediastínicos de trayecto normal. Discreta ateromatosis calcificada de arco aórtico y origen de las arterias subclavias. Catéter de reservorio pectoral derecho con extremo distal insinuado en aurícula derecha. La vena cava superior se encuentra disminuida de calibre en relación a la presencia de catéter, asociado la presencia de colaterales derechas. No se observan linfonodos mediastínicos aumentados de tamaño. Esqueleto torácico sin lesiones traumáticas ni infiltrativas evidentes. Tiroides no evaluable. Gastrostomía bien situada.
Impresión diagnóstica: Examen sin evidencia tromboembolismo pulmonar en los segmentos evaluados. Masa sólida del lóbulo superior izquierdo, de mayor tamaño respecto estudio anterior, asociado nódulos satélites y adenopatía hiliar ipsilateral, que también han progresado respecto a control previo. Mínimo neumotórax laminar derecho. Enfermedad pulmonar difusa fibrosante, sin cambios. Signos de hipertensión pulmonar. Cardiomegalia. Signos sugerentes de una trombosis crónica de la vena cava superior. Discreta ateromatosis calcificada de arco aórtico y origen de las arterias subclavias.